TC de tórax
Descripción de hallazgos: Vía aérea principal permeable. Enfisema pulmonar de predominio centrolobulillar en la regiones superiores. Opacidades lineales en ambos lóbulos inferiores con leve dilatación bronquial. En la base hemitórax izquierdo se observa una atelectasia aspecto crónico adyacente a la superficie diafragmática. Mínima cantidad líquido pleural izquierdo. En el segmento superior del lóbulo inferior izquierdo se observa una opacidad redondeada, que borra contornos vasculares, con broncograma aéreo en su espesor y que retrae estructuras adyacentes, , que mide hasta 3,8 cm de diámetro. Su densidad es de hasta 26 UH y sus contornos algo lobulados. Opacidad alargada aspecto residual en el lóbulo medio. Los nódulos cisurales izquierdos en relación a la lesión del lóbulo superior descrita previamente. Corazón de tamaño normal. Grandes vasos mediastínicos de calibre y trayecto normales. Placas calcificadas en vasos coronarios y en la aorta. No se observa linfonodos mediastínicos aumentados de tamaño. Esqueleto sin lesiones destructivas evidentes. Disminución del tórax cuerpos vertebrales dorsales y foco de esclerosis en cuerpo vertebral de T3. Fractura antigua del cuerpo del esternón
Impresión diagnóstica: Enfisema pulmonar. Lesión masiforme del segmento superior del lóbulo inferior izquierdo cuya naturaleza que puede corresponder a una lesión inflamatoria o neoplásica. Se sugiere controlar.